HALLAZGOS: En el territorio vascular pulmonar no se observan defectos de llene que sugieran tromboembolismo. El tronco de la arteria pulmonar es de calibre normal, mide 27 mm. Corazón de tamaño normal. La relación ventrículo derecho-ventrículo izquierdo es menor de 1. Aorta torácica de trayecto y calibre conservado, con cambios ateromatosos. Linfonodos mediastínicos de tamaño normal. Linfonodos hiliares bilaterales levemente aumentados de tamaño. Tráquea y bronquios permeables. Escasos quistes enfisematosos bilaterales. No se observan focos de condensación. Opacidades en vidrio esmerilado, posiblemente secundario a hipoinsuflación. No se observa derrame pleural. Pequeña lesión hipodensa en cuerpo vertebral dorsal, inespecífica.
IMPRESIÓN: Examen sin hallazgos sugerentes de tromboembolismo pulmonar o sobre carga de cavidades derechas. Linfonodos hiliares bilaterales levemente aumentados de tamaño.